Informe de TC de tórax

Hallazgos:
Examen limitado por artefacto de movimiento respiratorio y adquisición en espiración. Árbol traqueo-bronquial principal permeable. Pequeño traqueocele en el tercio superior de la tráquea. Enfisema centrolubilillar leve. Atelectasias subsegmentarias bibasales. No se observa imágenes de condensación Derrame pleural laminar bilateral. Corazón de tamaño normal. No se observa derrame pericárdico. Vasos mediastínicos de calibre conservados Ateromatosis aortica. Stent coronario. No se observa adenopatías en el mediastino. Fracturas costales izquierdas, del 3° al 8° arcos costales izquierdos, sin desplazamiento significativo. Del 8° arco presenta fractura en dos puntos. Aumento de volumen de las partes blandas de la pared torácica adyacente a los focos de fractura. Signos de edema del tejido adiposo subcutáneo de la pared torácica. Abundante tejido mamario bilateral. Nódulo subcutáneo en pared torácica anterolateral y superior derecha, con densidad tejido adiposo de 59 mm, con finos tabiques, bien delimitado. Signos de daño hepático crónico con severa ascitis y circulación colateral.

Impresión diagnóstica:
Múltiples fracturas costales izquierdas. Enfisema pulmonar leve. Ateromatosis aórtica y coronaria. Signos de daño hepático crónico con hipertensión portal. Nódulo de estirpe lipomatosa en pared torácica anterolateral derecha, posiblemente lipoma.